Informe de TC de tórax

Descripción de hallazgos:
Árbol traqueo bronquial principal permeable. No se observan focos de condensación. Pequeño nódulo de 2 mm en el segmento anterior del lóbulo superior izquierdo, sin cambios (imagen 70). No se observa nódulos mayores de 3 mm. No se observa derrame pleural ni neumotórax. Grandes vasos mediastínicos de calibre y trayecto conservado. Placas ateromatosas calcificadas aorto-coronarias y de vasos supraaórticos. Corazón de tamaño normal. No se observan linfonodos mediastínicos aumentados de tamaño. Catéter de quimioterapia subcutáneo izquierdo, con extremo distal en vena cava superior. Esqueleto óseo sin lesiones destructivas.

Impresión:
Examen sin variaciones respecto a estudio previo.